Hallazgos: Examen técnicamente adecuado, con buena opacificación de la arteria pulmonar y sus ramas. Defectos de llene en el árbol arterial pulmonar compatibles con trombos en arterias segmentarias para todos los segmentos de los lóbulos derechos e izquierdos, de aspecto reciente. Tronco de la arteria pulmonar de 27 mm de diámetro. Cámaras cardiacas de tamaño conservado, con relación VD/VI < 1. Grandes vasos mediastínicos sin alteraciones. Arco aórtico con pequeñas placas marginales calcificadas. No se observan linfonodos mediastínicos aumentados de tamaño. Superficies pleurales y pericardio sin alteraciones. Árbol traqueo-bronquial principal permeable. Pulmones adecuadamente insuflados, sin imágenes de condensación ni nódulos mayores a 3mm. Atelectasias subsegmentarias bibasales, mayor a derecha. Esqueleto torácico sin lesiones traumáticas ni infiltrativas evidentes. Incidentalmente aneurisma calcificado esplénico de 14mm.
Impresión diagnóstica: Tromboembolismo pulmonar multisegmentario bilateral sin signos de sobrecarga ventricular derecha Telefónicamente se habla con Dr. [NOMBRE], residente de ginecología, a las 22:00 hrs sobre diagnóstico de la paciente, hoy 26.10.2016.